TC de tórax
Hallazgos: Examen técnicamente adecuado, con buena opacificación de la arteria pulmonar y sus ramas. Y limitado por artefacto de respiración del paciente. No se observan defectos de llene en el árbol arterial pulmonar compatibles con trombos. Tronco de la arteria pulmonar de 29 mm de diámetro. Relación VD/VI < 1. Grandes vasos mediastínicos sin alteraciones. Árbol traqueo-bronquial principal permeable. Perdida del plano de clivaje traqueo esofágico a nivel del segmento medio del esófago sugerente de fístula traqueoesofágica. Adenopatías mediastínicas prevasculares Corazón de tamaño normal. con crecimiento auricular izquierdo Derrame pleural bilateral asociado a condensaciones atelectásicas bibasales. Extenso derrame pericardico. Artefactos de movimiento, engrosamiento de los septos interlobulillares y áreas en vidrio esmerilado compatibles con edema. Cambios degenerativos del esqueleto torácico.
Impresión: Examen sin evidencias de tromboembolismo pulmonar. Extenso derrame pericárdico que puede participar en fenómeno de taponamiento cardiaco. Crecimiento e cavidades cardiacas de predominio auricular izquierdo Derrame pleural bilateral. Signos de edema pulmonar. Imagen sugerente de fístula traqueoesofágica. Adenopatías mediastínicas.